Hallazgos:
Árbol traqueo-bronquial principal permeable. Pulmones adecuadamente insuflados, sin imágenes de condensación. Nódulo calcificado de 6 mm en el segmento basal anterior izquierdo. Superficies pleurales y pericardio sin alteraciones. Corazón de tamaño normal. Grandes vasos mediastínicos de trayecto y calibre normales. No se observan linfonodos mediastínicos aumentados de tamaño. Linfonodo subaórtico calcificado. Esqueleto torácico sin lesiones traumáticas ni infiltrativas evidentes. Espondilosis dorsal. Foco de enostosis en vertebra dorsal inferior. Nódulo tiroideo derecho de 6 mm.

Impresión:
Examen sin evidencia de diseminación secundaria. Nódulo tiroideo derecho.